Descripción de hallazgos: Árbol tráqueo-bronquial principal permeable. Grandes vasos mediastínicos de trayecto normal. La aorta ascendente mide 43 mm y la descendente 30 mm. Placas de calcio en la pared aórtica y en arterias coronarias. Pulmones bien insuflados, con opacidades lineales bilaterales de aspecto cicatricial en lóbulos superiores, y tres nódulos calcificados de 2 mm en LSI y uno en el segmento apical del LSD de 2 mm. No se observa derrame pleural. No se observa linfonodos mediastínicos aumentados de tamaño. Corazón de tamaño normal. Pericardio sin alteraciones. Glándula tiroides disminuida de volumen.
Impresión diagnóstica: Bandas bilaterales de aspecto cicatricial. Dilatación leve de aorta ascendente. Aterosclerosis aórtica y coronaria.